Descripción de hallazgos: Examen técnicamente adecuado, con buena opacificación de la arteria pulmonar y sus ramas. No se observan defectos de llene en el árbol arterial pulmonar compatibles con trombos. Tronco de la arteria pulmonar de 23 mm de diámetro. Cámaras cardiacas de tamaño conservado, con relación VD/VI < 1. Ateromatosis cálcica de la aorta torácica, resto de grandes vasos mediastínicos sin alteraciones. No se observan linfonodos mediastínicos aumentados de tamaño. Pericardio sin alteraciones. No se observa derrame pleural. Árbol traqueo-bronquial principal permeable. Pulmones adecuadamente insuflados. Imágenes en vidrio esmerilado en el segmento basal posterior derecho. Nódulo tiroideo derecho de 5 mm. Esqueleto torácico sin lesiones. En forma incidental se observa en el segmento V del hígado una lesión hipodensa de 8 mm. Colelitiasis.
Impresión diagnóstica: Examen sin evidencias actuales de tromboembolismo pulmonar. Imágenes en vidrio esmerilado en el segmento basal posterior derecho de aspecto inespecífico, posiblemente en contexto inflamatorio - infeccioso o ser secundarios a hipoinsuflación. Ateromatosis aórtica. Lesión focal hepática hipodensa, de naturaleza indeterminada. Colelitiasis.